HALLAZGOS:
Árbol tráqueo-bronquial principal permeable. Grandes vasos mediastínicos de trayecto y calibre normal. Pulmones moderadamente insuflados, con múltiples focos bilaterales de condensación, mayor compromiso en región central de lóbulo superior derecho, asociadas a opacidades bilaterales irregulares, parcheadas en vidrio esmerilado. Condensación atelectásica de segmento basal posterior de lóbulo inferior izquierdo. No se observa nódulos pulmonares. Leve derrame pleural bilateral, mayor a izquierda. Linfonodos cervicales y pretraqueales de hasta 8mm. Corazón de tamaño normal. En cortes tomográficos de abdomen superior se observa hígado de densidad normal, disminuido de tamaño, de bordes romos, contornos lobulados, con prominencia de las cisuras, e hipertrofia relativa del lóbulo caudado. Linfonodos de hasta 8mm. en ligamento gastrohepático. Aorta de calibre normal, con leve calcificación del arco, extensa calcificación coronaria.Placas calcificadas en ostium de tronco celiaco.

IMPRESIÓN DIAGNÓSTICA:
Patrón de relleno alveolar multifocal, sugerente de neumonía viral. Leve derramen pleural bilateral. Signos de daño hepático crónico. Ateromatosis aortica y coronaria.